Descripción de hallazgos:
Vía aérea principal permeable. No se observa focos de condensación ni nódulos pulmonares mayores de 5 mm. Bandas atelectásicas en lóbulo medio y língula. Glándula tiroides aumentada de tamaño, con un nódulo heterogéneo en el lóbulo izquierdo de 18 mm. Grandes vasos mediastínicos permeables y de calibre conservado. Corazón de tamaño normal, no se observa derrame pericárdico. Hernia hiatal por deslizamiento, con fondo gástrico ascendido al tórax. Linfonodos mediastínicos normales. Sin lesiones óseas de aspecto agresivo.

Impresión:
Bocio nodular. Hernia hiatal.